Hallazgos:
Árbol traqueobronquial principal permeable. No se observa imágenes de condensación. Pequeño nódulo pulmonar en vidrio esmerilado de 4 mm en segmento basal lateral en el lóbulo inferior izquierdo (imagen 254), sin cambios. No se observa derrame pleural ni pericárdico. Grandes vasos mediastínicos de calibre y trayecto conservados. Pequeñas placas calcificadas marginales en el arco aórtico y en el origen de la arteria carótida común derecha. Corazón de tamaño normal. No se observa derrame pericárdico. Calcificaciones coronarias y cambios postquirúrgicos de revascularización miocárdica. No se observa linfonodos mediastínicos mayores de 10 mm. Esqueleto torácico sin evidencia de lesión traumática ni destructiva. Alambres de esternotomía continuos. No se observa dehiscencia ni osteólisis en la esternotomía. Costilla cervical derecha fusionada con el primer arco costal. Aumento de volumen y densidad de las partes blandas de la articulación esternoclavicular derecha. Nódulo tiroideo derecho hipodenso de 14 mm.

Impresión diagnóstica:
Enfermedad ateromatosa de arterias coronarias tratada. Signos de sinovitis esternoclavicular derecha. Ateromatosis aórtica. Nódulo tiroideo derecho, sin cambios significativos.